TC DE TÓRAX

HALLAZGOS:
Persiste un nódulo de 4 mm adyacente a la cisura menor a derecha y un pequeño nódulo de 4 mm en el segmento basal lateral del lóbulo inferior izquierdo. No han aparecido otros nódulos. No se observan focos de condensación. Grandes vasos de configuración y calibre conservado. Corazón de tamaño normal. No se observan linfonodos hiliares o mediastínicos aumentados de tamaño.

IMPRESIÓN:
Pequeños nódulos pulmonares sin cambios al comparar con estudio previo.